TOMOGRAFÍA COMPUTADA DE TÓRAX

HALLAZGOS:
Árbol traqueo-bronquial principal permeable. Amputación de los bronquios segmentarios para la língula. Masa pulmonar cavitada de que compromete el lóbulo superior izquierdo en la língula que en el presente control mide aproximadamente 8 cm, lo que representa crecimiento con respecto al estudio previo. A telectasias cicatriciales con bronquiolectasias por tracción en el segmento anterior de lóbulo superior izquierdo, lóbulo inferior izquierdo y lóbulo medio. Atelectasias subsegmentarias bibasales. No se identifica derrame pleural ni neumotórax. Corazón de tamaño normal. Grandes vasos mediastínicos de calibre y trayecto normales. Linfonodos mediastínicos de hasta 9 mm. Adenopatía hiliar izquierda poco delimitada en estudio no contrastado, de aproximadamente 16 mm. Secuelas de fracturas costales derechas y de las plataformas vertebrales de de T7 y T9, sin variaciones.

IMPRESIÓN:
Lesión cavitada en lóbulo superior izquierdo, de evolución y características sugerentes de neoplasia broncogénica. Imagen sugerente de adenopatía en el hilio pulmonar izquierdo. Cicatrices pulmonares bilaterales y bronquiectasias bilaterales. Secuelas de fracturas costales y vertebrales.